HALLAZGOS: Examen técnicamente adecuado, con buena opacificación de la arteria pulmonar y sus ramas. No se observan defectos de llene en el árbol arterial pulmonar compatibles con trombos. Tronco de la arteria pulmonar de 32 mm de diámetro. Cámaras cardiacas de tamaño conservado, con relación VD/VI < 1. Grandes vasos mediastínicos sin alteraciones. Ateromatosis parcialmente calcificada arco aórtico, de vasos supraaórticos y arterias carótidas. No se observan linfonodos mediastínicos aumentados de tamaño. Superficies pleurales y pericardio sin alteraciones. Árbol traqueo-bronquial principal permeable. No se observan imágenes de condensación ni nódulos leve de 6 mm. Esqueleto torácico sin lesiones de aspecto agresivas. Espondilosis dorsal. Tiroides aumentada de tamaño, presenta un diámetro antero posterior de 49 mm en el lóbulo derecho.
IMPRESIÓN: Examen sin evidencias de tromboembolismo pulmonar. Aumento del tamaño tiroideo que se sugiere estudiar forma dirigida.